INFORME DE TC DE TÓRAX
DESCRIPCIÓN DE HALLAZGOS: Examen limitado por artefacto de movimiento respiratorio y estudio adquirido en espiración. Traquea y bronquios fuentes permeables. Condensación y atelectasia de gran parte de los lóbulos inferiores y, en menor medida del lóbulo medio. Mínimo enfisema centrolobulillar en lóbulos superiores. Opacidad de relleno alveolar en el segmento apical del lóbulo superior derecho. Extenso derrame pleural derecho y moderado a izquierda, ambos con densidad líquida. No se observa neumotórax. Grandes vasos mediastínicos de calibre conservado. Corazón algo aumentado de tamaño, con crecimiento de las aurículas. Linfonodos mediastínicos menores de 10 mm.
IMPRESIÓN: Extenso derrame pleural derecho y moderado a izquierda. Condensación y atelectasia de los lóbulos inferiores y pequeño foco de relleno alveolar en el lóbulo superior derecho. Cardiomegalia. Ateromatosis cálcica aórtica.